TOMOGRAFÍA COMPUTADA DE TÓRAX
HALLAZGOS: Arbol tráqueo bronquial principal permeable, se observan secreciones en la porción declive de la tráquea. Extenso derrame pleural bilateral que ocupa 50% del volumen del hemitórax a derecha y más de un 65% a izquierda, que se asocia a atelectasias completa del LII y casi completa del LID, y atelectasia de regiones posteriores de los lóbulos superiores y medio. Ocupación de bronquios segmentarios por secreciones en el lado izquierdo. Corazón de tamaño normal. Grandes vasos mediastínicos de trayecto normales. La aorta ascendente es prominente, sin embargo mide menos de 40 mm. Catéter venoso central subclavio derecho con extremo distal en vena cava superior. Ateromatosis cálcica aórtica y de vasos supraaórticos. Algunos linfonodos paratraqueales inferiores izquierdos aumentados de tamaño hasta 10 mm. Esqueleto torácico sin lesiones. Tiroides heterogénea, lo que puede estar en contexto de un proceso inflamatorio crónico.
IMPRESIÓN DIAGNÓSTICA: Extenso derrame pleural bilateral asociado a atelectasias pasivas, mayores en los lóbulos inferiores. Ateromatosis aórtica y de ramas supraaórticas. Adenopatías mediastínicas de aspecto inespecífico.